Descripción de hallazgos: Aorta torácica permeable, sin placas de ateroma significativas. No se observa calcificaciones en la raíz aórtica ni en la aorta ascendente. Medidas de la aorta (en mm): Plano valvular 35 x 27 Región sinusal 36 x 40 x 36 Unión sinotubular 37 x 35 Aorta ascendente 39 x 41. Arco transverso 28 x 28. Istmo 25 x 25. Aorta supradiafragmática 22 x 27 Troncos supraaórticos, tronco celíaco, arteria mesentérica superior y arterias renales permeables en el origen, sin zonas de estenosis significativas. Válvula aórtica funcionalmente bicúspide por aparente fusión de los velos coronarios. Corazón aumentado de tamaño a expensas de las cavidades izquierdas. Aumento de grosor difuso de la pared del VI. No se observa derrame pericárdico. El tronco arteria pulmonar de calibre normal. No se identificaron adenopatías. Vía aérea principal permeable. Secuelas de traqueostomía. No se observa focos de condensación ni nódulos pulmonares de carácter sospechoso. Atelectasias en banda en lóbulos superior e inferior derecho. No se observan lesiones óseas de carácter agresivo ni derrame pleural. Hernia de la línea media supraumbilical con contenido adiposo, por defecto de aproximadamente 42 mm de diámetro transverso, sin signos de complicación.
Impresión: Dilatación de la raíz aórtica y aorta ascendente, estable. Dilatación de cavidades cardíacas izquierdas e hipertrofia ventricular izquierda. Válvula aórtica bicúspide.